Tomografía computada de tórax

Descripción de hallazgos:
Tubo traqueal a 20 mm de la carina. Tráquea distal y bronquios principales derecho e izquierdo permeables, con falta de representación de los bronquios segmentarios para el lóbulo inferior izquierdo, posiblemente en relación a foco de condensación. Numerosas opacidades de relleno alveolar y en vidrio esmerilado asociadas a engrosamiento bronquial en el lóbulo superior izquierdo, língula, lóbulo medio y en ambos lóbulos inferiores. Condensación del lóbulo inferior izquierdo y otros pequeños focos de condensación en lóbulo superior izquierdo, língula y segmento basal posterior del lóbulo inferior derecho. No se observa derrame pleural. Pericardio sin alteraciones. Grandes vasos mediastínicos permeables, de calibre normal. Pequeñas placas calcificadas ateromatosas en arco aórtico. Corazón de tamaño normal. No se observan linfonodos mediastínicas aumentadas de tamaño. Catéter venoso yugular derecho, con extremo distal en vena cava superior. Parénquima tiroideo de aspecto heterogéneo.

Impresión:
Condensación del lóbulo inferior izquierdo y otros pequeñas focos de condensación bilaterales de aspecto infeccioso. Ateromatosis aórtica.